Hallazgos:
No se observa contacto directo del corazón, ni los grandes vasos del mediastino con la cara posterior del esternón. La aorta torácica presenta aneurisma del segmento ascendente tubular que alcanza 50 mm, no presenta calcificación significativa en su trayecto torácico. Moderada a severa calcificación de la válvula aórtica. No hay calcificaciones coronarias. Mínimo engrosamiento del pericardio, sin calcificaciones ni derrame. Corazón aumentado de tamaño. No hay masas ni adenopatías en mediastino. Tráquea y bronquios principales permeables, pulmones regularmente insuflados, sin foco de consolidación.

Impresión diagnóstica:
Aneurisma de aorta ascendente, no hay calcificaciones significativas de la aorta torácica. Esclerosis calcificada acentuada de la válvula aórtica.